Informe de TC de tórax
Descripción de hallazgos: Artefacto por movimiento cardíaco y subóptima opacificación de la arteria pulmonar y sus ramas segmentarias. En estas condiciones, no se observa defectos de llene sugerentes de trombos en sus ramas principales. Arteria pulmonar a nivel de la bifurcación de calibre normal. Cámaras cardiacas de tamaño normal, sin desviación de septo y con relación VD/VI menor a 1. Leve derrame pericárdico. Árbol tráqueo-bronquial principal permeable. Restantes vasos mediastínicos de trayecto y calibre normal. Al menos 4 nódulos pulmonares derechos lobulados e irregulares, de hasta 27 mm, compatibles con metástasis. Presencia de engrosamiento septal liso y del intersticio axial bilateral, especialmente en la vecindad de los nódulos antes descritos. Focos de vidrio esmerilado en lóbulos superiores y una condensación en el segmento apicoposterior del izquierdo. Atelectasias subsegmentarias bibasales. Moderado derrame pleural bilateral. No se observa linfonodos mediastínicos aumentados de tamaño. Esqueleto torácico sin lesiones destructivas.
Impresión: Examen negativo para tromboembolismo pulmonar. Nódulos pulmonares derechos compatibles con metástasis. Engrosamiento intersticial bilateral, que plantea la posibilidad de una diseminación linfática de adenocarcinoma o edema intersticial. Moderado derrame pleural bilateral y leve derrame pericárdico.